Tomografía computada de tórax
Descripción de hallazgos: Adecuado contraste de arteria pulmonar y ramas principales. Dilatación y defectos de llene centrales que comprometen ramas subsegmentarias apicales, anteriores y posteriores del lóbulo superior derecho y basal posterior del lóbulo inferior izquierdo, compatible con trombos. Tronco de la arteria pulmonar de calibre normal, mide 23 mm. Corazón de tamaño conservado, con una relación VD - VI menor de 1. Aorta torácica de calibre normal. Placas de ateroma parcialmente calcificadas en troncos supraaórticos, especialmente en el origen de la arteria subclavia izquierda. Linfonodos mediastínicos de tamaño normal. Linfonodos hiliares izquierdos de hasta 9 mm, inespecíficos. No se observa derrame pleural. Vía aérea principal permeable. No se observan focos de condensación. Atelectasias subsegmentarias en lóbulos superiores, mayor a izquierda y lóbulo inferior derecho. No se observan nódulos pulmonares sospechosos. Esqueleto óseo torácico sin lesiones destructivas.
Impresión diagnóstica: Tromboembolismo pulmonar subsegmentario bilateral de aspecto agudo, sin signos de sobrecarga ventricular. Ateromatosis de troncos supraaórticos.